Tomografía computada de tórax
Hallazgos: Vía aérea principal permeable. Engrosamiento bronquial bilateral de contorno liso. Múltiples opacidades centrolobulillares, extensas áreas de árbol en brote, focos de condensación lobulillar y engrosamiento de paredes bronquiales y bronquiolares de distribución difusa con predominio en segmentos superiores y periféricos. Opacidad en banda irregular del LSD de aspecto cicatricial. No se observa derrame pleural ni neumotórax. Silueta cardiaca y vasos mediastínicos de tamaño conservado. No se observan linfonodos mediastínicos aumentados de tamaño. Posibles adenopatías hiliares reactivas. Cambios degenerativos de columna dorsal.
Impresión: Múlitples opacidades centrolobulillares, árbol en brote y focos de condensación lobulillares asociado a enfermedad de la vía aérea, lo que sugiere como primera posibilidad una bronquiolitis infecciosa.